TC DE TÓRAX
HALLAZGOS: Examen técnicamente adecuado, con buena opacificación de la arteria pulmonar y sus ramas. No se observan defectos de llene en el árbol arterial pulmonar compatibles con trombos. Tronco de la arteria pulmonar de 29 mm de diámetro. Corazón aumentado de tamaño, con relación VD/VI < 1. Aorta de calibre conservado, con placas de ateroma calcificadas en arco y segmento descendente. No se observan linfonodos mediastínicos aumentados de tamaño. Superficies pleurales y pericardio sin alteraciones. Árbol traqueo-bronquial principal permeable. Pulmones adecuadamente insuflados, sin imágenes de condensación ni nódulos mayores de 5mm. Pequeña opacidad en vidrio esmerilado en el LSD, de aspecto inespecífico. Esqueleto torácico sin lesiones traumáticas ni infiltrativas evidentes. En cortes visibles del abdomen se identifica una masa suprarrenal izquierda de 67 x 56 x 58 mm, heterogénea, con calcificaciones y escaso contenido adiposo en su espesor, y que muestra realce con el medio de contraste. Quistes hepáticos simples de hasta 54 mm.
IMPRESIÓN: Examen sin evidencias de tromboembolismo pulmonar. Dilatación de la arteria pulmonar Cardiomegalia. Ateromatosis aórtica. Masa suprarrenal izquierda que se sugiere estudiar dirigidamente. Quistes hepáticos simples.